Tomografía computada de tórax
Descripción de hallazgos: Árbol traqueobronquial principal permeable. Pequeño nódulo calcificado de 2 mm en el lóbulo medio (imagen 155), de aspecto benigno. No se identifican nódulos sospechosos. Finas bandas atelectásicas basales. No se identifican focos de condensación, derrame pleural ni neumotórax Corazón de tamaño normal. No se observa derrame pericárdico. Grandes vasos mediastínicos de calibre normal y permeables. No se observan adenopatías mediastínicas ni axilares. No se observan lesiones óseas de aspecto agresivo en esqueleto torácico. Imagen esclerótica en espina de la escápula derecha, que impresiona corresponder a un foco de enostosis. Electrodo de estimulación epipericárdica abandonado en pared torácica anterior.
Impresión: Pequeño nódulo calcificado en el lóbulo medio, benigno. Examen sin evidencia de diseminación torácica.